Tomografía computada de tórax

Hallazgos:
Tráquea y bronquios permeables. Engrosamiento bronquial bilateral moderado. No se observa dilatación. Parenquima pulmonar de estructura conservada, sin focos de condensación ni nódulos sospechosos. Opacidad lineal de aspecto residual en el segmento medial del lóbulo medio. Superficies pleurales normales. Grandes vasos de trayecto y calibre conservado. El tronco de la arteria pulmonar es de calibre normal, mide 23 mm. Corazón de tamaño normal. Pericardio sin alteraciones. Linfonodos hiliares y mediastínicos de tamaño normal.

Impresión:
Moderados signos inflamatorios bronquiales.